Informe de TC de tórax

Hallazgos:
Árbol traqueobronquial principal permeable. Atelectasias subsegmentarias bibasales, con mayor disminución de volumen del lóbulo inferior izquierdo. No se observan focos de condensación ni nódulos sospechosos mayores de 5 mm. Lóbulo de la vena ácigos como variante anatómica. No se observa derrame pleural ni pericárdico. No se identifican herniaciones diafragmáticas. Corazón aumentado de tamaño, con crecimiento de la aurícula izquierda. Calcificaciones en vasos coronarios. Tronco de la arteria pulmonar levemente dilatada, mide 31 mm, con relación arteria pulmonar/aorta menor de 1. Aorta torácica de calibre normal. Placas de ateroma calcificadas en aorta y arteria subclavia izquierda. Linfonodos mediastínicos de tamaño normal. Tiroides con nódulos hipodensos bilaterales de hasta 6mm y calcificación en lóbulo derecho. Esqueleto torácico sin lesiones agresivas evidentes. Cambios degenerativos de columna dorsal.

Impresión diagnóstica:
Ateromatosis aortocoronaria y de vasos supraaórticos. Signos de crecimiento auricular izquierdo. Nódulos tiroideos bilaterales. Atelectasia subsegmentarias bilaterales.